Hallazgos: Traquea y bronquios principales permeables, de calibre conservado. No se observa foco de condensación ni nódulos mayores a 3 mm. No se observan linfonodos mediastínicos, hiliares ni parietales aumentados. Vasos mediastínicos de calibre conservado. Calcificaciones parietales aorticas. Corazón de tamaño normal. No se observa derrame pleural ni pericárdico. Estructura ose sin hallazgos significativos.
Impresión: Ateromatosis aórtica.